Tomografía computada de tórax
Hallazgos: Árbol tráqueo-bronquial principal permeable. Grandes vasos mediastínicos de trayecto y calibre normales. Pulmones bien insuflados, sin imágenes de condensación ni nódulos. No se observa derrame pleural. No se observa linfonodos mediastínicos aumentados de tamaño. Corazón de tamaño normal. Reservorio de quimioterapia con catéter con extremo en vena cava superior.
Impresión: Examen sin hallazgos patológicos.